TOMOGRAFÍA COMPUTADA DE TÓRAX
HALLAZGOS: Derrame pleural bilateral de leve cuantía a izquierda y moderada cuantía a derecha. Condensación global de ambos lóbulos inferiores. Enfisema pulmonar centrolobulillar. Tubo endotraqueal a 2 cm de la carina. Tapón mucoso obliterando el bronquio intermedio. Discreto aumento de grosor del intersticio axial y periférico. En el mediastino medio y prevascular se observa algunos linfonodos discretamente aumentados de tamaño. Cámaras cardiacas discretamente aumentadas de tamaño. Abundantes placas calcificadas en las paredes aórticas y arterias coronarias.
IMPRESIÓN: Imágenes compatibles con neumonia bilobar. Tapón mucoso en el bronquio intermedio. Derrame pleural bilateral y signos de compromiso del intersticio axial en ambos pulmones, lo que puede guardar relación con algún grado de congestión pulmonar secundario a falla cardiaca. Enfisema pulmonar. Ateromatosis cálcica aórtica y coronaria.